TC de tórax

Hallazgos:
Examen técnicamente adecuado, con buena opacificación de la arteria pulmonar y sus ramas. Múltiples Defectos de llene hipodensos en la periferia del tronco y en rama principal derecha de la arteria pulmonar. defecto de llene central que en la rama para el segmento basal posterior del lóbulo inferior derecho. Falta de representación de las arterias pulmonares para los segmentos del lóbulo superior derecho. Tronco de la arteria pulmonar de 18 mm de diámetro. Cámaras cardiacas de tamaño conservado, con relación VD/VI < 1. Arteria pulmonar derecha disminuida de calibre debido a compresión extrínseca de una masa pulmonar en el hilio de 52 x 20 mm que se extiende al mediastino, asociada a múltiples conglomerados adenopáticos ipsi y contralaterales. otra masa pulmonar de 3 cm de similares características que en el segmento anterior del lóbulo superior derecho y que en el segmento apical mismo lóbulo. Pulmón izquierdo nódulos ni masas. Engrosamiento pleural irregular adyacente al segmento apical del lóbulo superior derecho. Leve derrame pleural derecho. Árbol traqueo-bronquial principal permeable. Pulmones sin imágenes de condensación. Esqueleto torácico sin lesiones traumáticas ni infiltrativas evidentes.

Impresión diagnóstica:
Signos de trombo embolismo pulmonar derecho de aspecto crónico, con algunos defectos de llene de aspecto agudo. Masas pulmonares derechas de aspecto neoplásico, asociada a conglomerados adenopáticos mediastínicos bilaterales, engrosamiento pleural y leve derrame pleural.